Tomografía computada de tórax

Descripción de hallazgos:
Árbol traqueobronquial principal permeable, con algunas secreciones en el lumen del bronquio fuente derecho. Persiste moderado neumotórax derecho, de similar cuantía que en examen previo, con leve mayor desplazamiento de las estructuras de línea media hacia la izquierda. Tubo de drenaje pleural con su extremo distal en la región apical del hemitórax ipsilateral. Disminución de la densidad en los focos de atenuación en vidrio esmerilado bilaterales y de la extensión de los focos de condensación en los lóbulos inferiores. Persiste lesión cavitada en el ápice del lóbulo superior derecho, de 51 mm de diámetro, cuyo grosor de la pared ha disminuido respecto a examen previo. Han aumentado de tamaño algunas de las lesiones quísticas de los lóbulos superiores. No se observa derrame pleural. No se observa neumomediastino ni neumotórax izquierdo. Grandes vasos mediastínicos de trayecto y calibre normales. Corazón de tamaño normal. No se observa derrame pericárdico. No se observan linfonodos mediastínicos aumentados de tamaño. Mínimo enfisema de partes blandas en la pared torácica anterior derecha. Sonda enteral con extremo distal en la unión gastroesofágica.

Impresión:
Moderado neumotórax derecho de similar cuantía que en estudio previo. Disminución de los focos de vidrio esmerilado y condensaciones bilaterales. Imágenes quísticas pulmonares bilaterales de mayor número y tamaño que en examen anterior.